Hallazgos:
Adecuado contraste de arteria pulmonar y ramas principales. Dilatación y defecto de llene en la rama para el segmento apical del lóbulo superior derecho, con extensión a ramas subsegmentarias, compatible con trombo. Tronco de la arteria pulmonar de calibre normal, mide 26 mm. Corazón de tamaño conservado, con una relación VD-VI menor de1. Aorta torácica de calibre normal. Algunas placas de ateroma mixtas parietales aórticas y en troncos supraaórticos. Vena cava superior izquierda persistente, drenando el seno coronario. No se identifica vena innominada. Linfonodos mediastínicos de tamaño normal. Hernia hiatal, con contenido adiposo, fondo y parte del cuerpo gástrico y asa de colon ascendida al tórax. No se observa derrame pleural. Vía aérea principal permeable. No se observa focos de condensación ni nódulos pulmonares sospechosos. Pequeños nódulos de 4 mm en el segmento anterior del lóbulo superior derecho y lateral del lóbulo medio. Esqueleto torácico sin lesiones destructivas, con secuelas de fracturas a derecha. Tiroides heterogénea, con algunos nódulos hipodensos bilaterales con calcificaciones.

Impresión diagnóstica:
Tromboembolismo pulmonar segmentario y subsegmentario derecho de aspecto reciente, sin signos de sobrecarga ventricular derecha. Ateromatosis aórtica y de troncos supraaórticos. Vena cava superior izquierda persistente. Pequeños nódulos pulmonares derechos de naturaleza indeterminada. Nódulos tiroideos. Hernia hiatal.